HALLAZGOS:
Arbol traqueobronquial principal permeable. Atelectasia cicatricial del lóbulo superior derecho. En el parénquima pulmonar no observo nódulos no calcificados. Hay algunos granulomas calcificados, bilaterales, los de mayor tamaño en el segmento superior del lóbulo inferior derecho asociado a áreas de disminución de la densidad del parénquima pulmonar, posiblemente por atrapamiento aereo. No observo signos de enfermedad pulmonar intersticial. En el mediastino no hay evidentes adenopatías. La aorta y la arteria pulmonar son de calibre normal. Corazón de tamaño normal, no observo alteraciones pericárdicas. No observo derrame pleural. Pequeña hernia hiatal.

IMPRESIÓN DIAGNÓSTICA:
No observo signos tomográficos de extensión intratorácica de su enfermedad de base. Atelectasia cicatricial del lóbulo superior derecho y múltiples granulomas pulmonares calcificados ¿secuela TBC?